TC de tórax
Descripción de hallazgos: Flap de disección de la aorta torácica, que se extiende desde el nivel del origen de la arteria subclavia izquierda hacia caudal hasta la arteria ilíaca común izquierda. Existe flap de disección retrógrado hacia los porción proximal de los troncos supraaórticos. La aorta torácica conserva calibre normal. El lumen verdadero es de menor calibre. El lumen falso se encuentra permeable. Cambios quirúrgicos de reemplazo valvular de aorta - raíz aórtica. Cámaras cardíacas de tamaño normal. Leve derrame pericárdico, con densidad de agua. Linfonodos mediastínicos de tamaño normal. Cambios de aspecto postquirúrgico en mediastino anterior, sin delimitarse colecciones. Derrame pleural bilateral, leve izquierda y severo a derecha, con densidad de agua y algunos lóculos en el lóbulo medio. Vía aérea principal permeable. Tubo traqueal a 30 mm de la carina. Atelectasia completa de los lóbulos inferiores y de los segmentos apical y posterior de lóbulo superior derecho. Catéteres centrales derechos con extremo distal en vena cava superior. Sonda enteral avanzada a abdomen. Tubos de drenaje en pleurales y mediastínicos. Alambres de esternotomía bien alineados. Esqueleto torácico sin lesiones infiltrativas. Aumento de densidad de las partes blandas de la pared toracoabdominal lateral derecha.
Impresión diagnóstica: Disección aórtica tipo B de Stanford, según lo descrito. Derrame pleural severo a derecha, con signos de loculación y leve a izquierda. Atelectasia de lóbulos inferiores y lóbulo superior derecho. Leve derrame pericárdico.